Tomografía computada de tórax
Hallazgos: Árbol traqueo-bronquial principal permeable. Reticulaciones subpleurales asociadas a bronquiolectasias por tracción, de predominio basal, sin panalización. Leve engrosamiento septal. No se observa imágenes de condensación ni nódulos sospechosos. Nódulo calcificado de 3 mm en el segmento posterior del LSD, benigno. Nódulo sólido de 4 mm adyacente a la cisura mayor izquierda, compatible con linfonodo intrapulmonar. En los cortes en espiración se observan hallazgos de atrapamiento aéreo en los lóbulos inferiores, lóbulo medio y lóbulo superior derecho. Superficies pleurales y pericardio sin alteraciones. Corazón de tamaño normal. Calcificaciones del anillo de la válvula mitral, y en menor medida, aórtico. Grandes vasos mediastínicos de trayecto y calibre normales. Calcificaciones parietales de la aorta descendente. No se observan linfonodos mediastínicos aumentados de tamaño. Hernia hiatal por deslizamiento. Cambios postquirúrgicos mamarios izquierdos, con clip inferoexterno. Pequeña calcificación de 2 mm, y nódulo ovalado de 9 mm en la misma mama, homogénea de contornos bien delimitados. Cambios degenerativos de la columna dorsal. No se observa lesiones traumáticas ni infiltrativas evidentes. Esteatosis hepática, con áreas de respeto perivesiculares. Pequeña calcificación de 2 mm en segmento III, benigna. Lumen gástrico ocupado con contenido con áreas hiperdensas espontáneas.
Impresión: Hallazgos compatibles con enfermedad pulmonar difusa con elementos de fibrosis, sin cambios significativos respecto a examen de septiembre de 2017. La presencia atrapamiento aéreo puede plantear una causa secundaria. Pequeño nódulo de mama izquierda. Ateromatosis aórtica.